Informe de TC de tórax

Descripción de hallazgos:
Árbol traqueobronquial principal permeable. Grandes vasos mediastínicos de trayecto y calibre normal. Pulmones bien insuflados, sin sombras de condensación. Pequeño nódulo de 7 mm adosado a la cisura menor, que impresiona corresponder a linfonodo. Enfisema centrolobulillar en el lóbulo superior derecho. No se observa derrame pleural. No se observa linfonodos mediastínicos aumentados de tamaño. Corazón de tamaño normal.

Impresión diagnóstica:
Enfisema leve.